TC de tórax
Antecedentes clínicos: Enfermedad pulmonar difusa. Se compara con tomografía de octubre del 2018.
Hallazgos: Vía aérea permeable. Leve retículo bilateral periférico sin predominio definido que se asocia a algunas bronquiectasias periféricas en los lóbulos inferiores adyacente a los senos costofrénicos. No se observan focos de condensación, vidrio esmerilado, nódulos o signos sugerentes de atrapamiento aéreo. Al comparar con estudio previo no se observan cambios significativos. Pleura normal. Aorta y arteria pulmonar de calibre conservado. Corazón de tamaño normal. Linfonodos hiliares y mediastínicos sin alteraciones. Esófago de grosor conservado. Estructura ósea sin lesiones destructivas o infiltrativas.
Impresión: Leve retículo bilateral con algunas dilataciones bronquiales basales que suponen un grado leve de fibrosis, sin cambios significativos al comparar con el estudio previo.